TC DE TÓRAX
DESCRIPCIÓN DE HALLAZGOS: Tráquea y bronquios principales permeables. No se observan focos de condensación pulmonares ni nódulos sospechosos. Focos de atrapamiento aéreo de ambas bases sin cambios. Ha aparecido tenue retículo subpleural en el segmento basal anterior del lóbulo inferior derecho y lateral del lóbulo medio. Reexpansión parcial de las atelectasias subsegmentarias basales izquierdas. Superficies pleurales sin alteraciones. Corazón de tamaño normal. Discreto derrame pericárdico. Calcificaciones coronarias y en el plano valvular mitral. No se observa remanente tímico. Grandes vasos mediastínicos de trayecto y calibre normal. Leve ateromatosis aórtica y de vasos supraaórticos. No se observan adenopatías mediastínicas. Linfonodo epipericárdico izquierdo de 6 mm, sin cambios. Bocio multinodular sin cambios. Pequeña hernia hiatal. Colecistolitiasis. Adenopatías gastrohepáticas de hasta 12 mm, sin cambios. Lesiones hipodensas renales derechas de hasta 45 mm sin cambios. No se observan lesiones óseas de aspecto agresivo. Alambres de esternotomía continuos.
IMPRESIÓN: Sin evidencia de recidiva ni diseminación torácica. Ha aparecido tenue retículo subpleural basal derecho aislado, inespecífico. Reexpansión parcial de las atelectasias subsegmentarias basales izquierdas. Discreto derrame pericárdico, de menor cuantía. Ateromatosis aortocoronaria y suraaórtica. Degeneración esclerótica valvular mitral. Bocio multinodular de similares características. Colecistolitiasis, adenopatías gastrohepáticas y lesiones renales derechas sin cambios.